TC DE TÓRAX

HALLAZGOS:
Vía aérea principal permeable. Discreto engrosamiento parietal bronquial difuso. No se observa focos de condensación. Retículo periférico pulmonar bilateral de predominio basal, asociado a tenue vidrio esmerilado y bronquiolectasias por tracción, que no ha variado significativamente respecto a estudio previo. No ha aparecido panal. No se identifica nódulos pulmonares de carácter sospechoso. Algunos nódulos calcificados, benignos. No se identifica derrame pleural. Pequeños nódulos hipodensos tiroideos. Grandes vasos mediastínicos de calibre normal. Calcificaciones parietales aórticas. Corazón de tamaño normal, no se observa derrame pericárdico. Calcificaciones en arterias coronarias. No se observan adenopatías. Linfonodos calcificados hiliares derechos, uno de ellos se introduce parcialmente en un quiste subpleural de 9 mm del lóbulo medio. Hernias diafragmáticas posteriores bilaterales con contenido adiposo. Sin lesiones óseas de carácter agresivo.

IMPRESIÓN DIAGNÓSTICA:
Enfermedad pulmonar intersticial fibrosante, con patrón de probable neumonía intersticial usual, estable. Ateromatosis aortocoronaria. Nódulos tiroideos.